Hallazgos:
Masa pulmonar central izquierda, de 36 mm de diámetro transverso, que engloba las estructuras broncovasculares hiliares, estenosando la rama arterial interlobar y las del lóbulo superior, amputando las rama del segmento ápico-posterior. Amputa también, la división superior del bronquio del lóbulo superior. El parénquima pulmonar del lóbulo superior adyacente, presenta densidad en vidrio esmerilado probablemente post radioterapia. Engrosamiento septal del LSI que puede estar en contexto de ectasia linfática o linfangitis carcinomatosa. No se observan otras masas, nódulos pulmonares o focos de condensación. Moderado enfisema paraseptal y centroacinar difuso, mayormente en lóbulos superiores. Conglomerado de adenopatías con centro hipodenso a nivel prevascular, midiendo en conjunto 30 mm. No se identifican otras adenopátias mediastínicas, hiliares o parietales. Grandes vasos mediastínicos de trayecto y calibre normales. No se observa derrame pleural. Corazón de tamaño normal. No hay derrame pericárdico. Estructura ósea sin hallazgos relevantes que consignar.

Impresión diagnóstica:
Masa pulmonar izquierda, según lo descrito. Adenopatías mediastínicas ipsilaterales. Cambios post actínicos en el LSI. Moderado enfisema pulmonar.